TC DE TÓRAX
HALLAZGOS: Tráquea y bronquios permeables y de calibre conservado. No se observan nódulos ni focos de condensación. Leves imágenes de enfisema pulmonar. Superficies pleurales normales. Grandes vasos de configuración y calibre conservado. Corazón de tamaño normal. No se observan linfonodos hiliares o mediastínicos aumentados de tamaño.
IMPRESIÓN: Examen sin hallazgos sugerentes de diseminación secundaria intra torácica.